TOMOGRAFÍA COMPUTADA DE TÓRAX

HALLAZGOS:
Árbol traqueo-bronquial principal permeable. No se observan imágenes de condensación. Nódulo sólido de 5 mm de morfología poligonal en el lóbulo medio (imagen 197), que puede corresponder a un linfonodo intra pulmonar. No se observan otros nódulos pulmonares mayores de 4 mm. Pericardio sin alteraciones. No se observa derrame pleural. Grandes vasos mediastínicos de calibre y trayecto conservados. Tronco de la arteria pulmonar mide 28 mm. Corazón de tamaño normal. No se identifican linfonodos mediastínicos mayores de 10 mm. Esqueleto torácico sin lesiones de aspecto destructivo ni infiltrativo.

IMPRESIÓN DIAGNÓSTICA:
Examen sin hallazgos patológicos significativos.